Informe de TC de tórax

Descripción de hallazgos:
Vía aérea principal permeable. Opacidades en vidrio esmerilado, pulmonares bilaterales de distribución en parche, de predominio en los lóbulos superiores, de menor cuantía que en angiotac de octubre de 2013. Enfisema paraseptal leve en lóbulos superiores. No se observa derrame pleural ni neumotórax. Aorta ascendente aumentada de calibre hasta 42 mm. Extensas placas de ateroma parietales parcialmente calcificadas aórticas y en tronco supraaórticos, con compromiso de aproximadamente un 50% del calibre del lumen de la arteria subclavia izquierda. Corazón de tamaño conservado. Calcificaciones en arterias coronarias. Linfonodos mediastínicos de tamaño normal. Reservorio de quimioterapia en pared torácica anterior derecha con catéter con extremo en vena cava superior.

Impresión:
Examen sin evidencia de diseminación intratorácica de enfermedad de base. Opacidades en vidrio esmerilado pulmonares bilaterales de menor cuantía que en examen previo. Enfisema pulmonar. Dilatación de la aorta ascendente. Ateromatosis cálcica aórtica, de arterias coronarias y de troncos supraaórticos.